DESCRIPCIÓN DE HALLAZGOS: Tráquea y bronquios permeables, de calibre normal. Parénquima pulmonar sin focos de condensación ni nódulos sospechosos. Persiste un pequeño nódulo de 2 mm en el lóbulo inferior izquierdo. Superficies pleurales normales, sin derrame. Grandes vasos del mediastino y corazón sin variaciones. No se observan linfonodos hiliares o mediastínicos aumentados de tamaño. No se identifican lesiones óseas.
IMPRESIÓN: Examen sin cambios al comparar con estudio anterior y sin hallazgos sugerentes de diseminación de su enfermedad en el tórax.